TC de tórax

Hallazgos:
Árbol tráqueo-bronquial principal permeable. Grandes vasos mediastínicos de trayecto y calibre normal, con algunas calcificaciones parietales en aorta. Escasas imágenes de enfisema paraseptal y centrolobulillar en ambos lóbulos superiores y algunas densidades nodulares centrolobulillares en vidrio esmerilado. Nódulo pulmonar calcificado de 10 mm en el lóbulo superior derecho y otro de 3 mm en el lóbulo medio. En el lóbulo medio se observan un nódulo calcificado de 3 mm y otro subpleural también de 3 mm. No se observa nódulos pulmonares solidos mayores de 3 mm. No se observa derrame pleural ni neumotórax. No se observa linfonodos mediastínicos aumentados de tamaño. Corazón de tamaño normal.

Impresión diagnóstica:
Escaso enfisema paraseptal y centrolobulillar de ambos lóbulos pulmonares superiores. Los nódulos centrolobulillares en vidrio esmerilado, pueden corresponder a bronquiolitis respiratoria. Nódulos pulmonares calcificados de aspecto benigno.